Tomografía computada de tórax
Hallazgos: Vía aérea principal permeable. Engrosamiento difuso de las paredes bronquiales. No se observa condensaciones ni nódulos de carácter sospechoso, tampoco derrame pleural. Grandes vasos mediastínicos con dilatación de la aorta ascendente, mide 41 mm. Placas de ateroma calcificadas parietales en la unión sino tubular y aorta descendente, así como en el origen de la arteria subclavia izquierda. No se observa calcificaciones en la aorta ascendente tubular. El tronco arterial pulmonar mide 31 mm. Corazón de tamaño conservado. No se observa derrame pericárdico. Extensas calcificaciones coronarias. No se observaron adenopatías ni lesiones óseas de carácter agresivo.
Impresión: Ateromatosis aortocoronaria. Dilatación de aorta ascendente y de la arteria pulmonar.